Informe de TC de tórax

Hallazgos:
Árbol traqueobronquial principal permeable. Opacidad nodular en vidrio esmerilado de 5 mm en el segmento apical de lóbulo superior derecho (imagen 115), con otro nódulo subsólido de 2 mm periférico. No se observa focos de condensación. Pequeña adherencia pleuropulmonar parcialmente calcificada en el segmento apical del lóbulo superior derecho. No hay evidencia de derrame pleural ni pericárdico. Corazón de tamaño normal. Calcificaciones de las arterias coronarias. Grandes vasos mediastínicos de trayecto y calibre habituales. Placas de ateroma parcialmente calcificadas en el arco aórtico, origen de la arteria subclavia izquierda y aorta descendente. No se observan adenopatías mediastínicas ni axilares. Reservorio de quimioterapia en plano subcutáneo de la región pectoral derecha con extremo distal de un en unión cavo atrial. Cambios degenerativos de la columna cervical. No se observa lesiones óseas traumáticas ni infiltrativas.

Impresión diagnóstica:
Pequeña opacidad nodular en vidrio esmerilado del lóbulo superior derecho, inespecífica. Ateromatosis aortocoronaria.